DESCRIPCIÓN DE HALLAZGOS: Examen técnicamente limitado por artefacto de movimiento respiratorio, con buena opacificación de la arteria pulmonar y sus ramas. No se observan defectos de llene en el árbol arterial pulmonar compatibles con trombos. Tronco de la arteria pulmonar de 32 mm de diámetro. Cámaras cardiacas de tamaño aumentado, con relación VD/VI < 1. Grandes vasos mediastínicos sin alteraciones. Calcificaciones parietales aórticas. No se observan linfonodos mediastínicos aumentados de tamaño. Superficies pleurales y pericardio sin alteraciones. Árbol traqueo-bronquial principal permeable, con secreciones escasas en la tráquea. Pulmones hipoinsuflados, con imágenes de condensación y atelectasia de segmentos basales de ambos lóbulos inferiores. No se observan nódulos mayores de 4 mm. Derrame pleural bibasal leve mayor a derecha. Esqueleto torácico sin lesiones. Sonda enteral con extremo distal en cámara gástrica.
IMPRESIÓN: Examen sin evidencias de tromboembolismo pulmonar. Condensación y atelectasia parcial de ambos lóbulos inferiores. Derrame pleural leve bibasal. Cardiomegalia. Aumento de calibre de la arteria pulmonar.